INFORME DE TC DE TÓRAX
HALLAZGOS: Vía aérea principal permeable. No se observa focos de condensación ni nódulos pulmonares sospechosos. Nódulo poligonal de 6 mm paracisural derecho, con aspecto de linfonodo pulmonar. No se observa derrame pleural. Algunos focos de engrosamiento pleural apicales. Grandes vasos mediastínicos permeables y de calibre normal. Corazón de tamaño normal. Linfonodos mediastínicos normales. No se observa adenopatías hiliares ni axilares. Esqueleto torácico sin lesiones destructivas.
IMPRESIÓN: Sin evidencia de diseminación secundaria.